DESCRIPCIÓN DE HALLAZGOS: Árbol tráqueo-bronquial principal permeable. Grandes vasos mediastínicos de trayecto y calibre normal. Se observan bandas atelectásicas en lóbulos medio e inferior derecho y língula y lóbulo inferior izquierdo, asociados a algunas pequeñas áreas de condensación, mas acentuado en lóbulo inferior izquierdo. Tenue opacidad en vidrio esmerilado bibasal. Pequeño nódulo pulmonar apical derecho, mide 4 mm No se observa derrame pleural. No se observa linfonodos mediastínicos aumentados de tamaño. Corazón de tamaño normal.
IMPRESIÓN: Bandas atelectásicas bibasales asociado a areas de condensación subsegmentaria, estos hallazgos pudieran en contexto de infección oportunista, considerar neumocistis y micobacterias dentro de los diagnosticos diferenciales. Correlacionar con antecedentes. Pequeño nódulo pulmonar apical derecho.